Descripción de hallazgos: Tráquea y bronquios de calibre normal. Leve engrosamiento bronquial difuso. Ocupación por contenido hipodenso de bronquio subsegmentario lateral del lóbulo medio, posiblemente secreciones, mayor que en estudio previo. Banda atelectásica en lóbulo medio. Mínimos cambios pulmonares postratamiento en el lóbulo superior izquierdo. No se observa lesiones nodulares pulmonares sospechosas ni áreas de condensación. No hay evidencias de derrame pleural. Corazón de tamaño normal. Arteria pulmonar de calibre conservado. Aorta de calibre y trayecto normales. Placas de ateroma de predominio hipodenso aórticas y en el origen de los troncos supraaórticos. Menor calibre de la vena yugular interna derecha, posiblemente por secuelas de trombosis. No se han agregado adenopatías en mediastino, axilas ni en hilios pulmonares. Cambios postquirúrgicos mastectomía izquierda. Nódulo sólido en el espesor del tejido mamario derecho de aproximadamente 12 mm. No se observa lesiones óseas destructivas. Foco nodular esclerótico en el cuerpo vertebral T11, posiblemente foco de enostosis.
Impresión: Nódulo mamario derecho, que se sugiere estudiar dirigidamente. Ateromatosis aórtica.